Informe de TC de tórax

Descripción de hallazgos:
Aneurisma sacular de la pared inferior del cayado aórtico de 40 mm de diámetro, con un cuello de 16 mm, ubicado 12 mm distal al origen de la arteria subclavia izquierda, sin signos de complicación. El resto de la aorta toráxica presenta calibre y trayecto normal, sin imágenes de hematomas intramurales ni flaps de disección. La aorta ascendente mide 33 mm. La aorta descendente mide 27 mm. Ateromatosis cálcica aórtica y de vasos supra aórticos. Tronco de la arteria pulmonar de 28 mm de diámetro. Corazón de tamaño normal. Calcificaciones coronarias y de la válvula aórtica. Linfonodo paratraqueal inferior derecho de 10 mm. Superficies pleurales y pericardio sin alteraciones. Contenido endoluminal en la tráquea, correspondiente a secreciones. Retículo, bronquioelectasias por tracción y panal con gradiente ápico basal de predominio en LID. Áreas de atenuación en mosaico y escaso enfisema centrolobulillar. Nódulo sólido con calcificación gruesa excéntrica de 5 mm en la língula (imagen 111), de aspecto benigno. No se observan lesiones traumáticas ni destructivas en el esqueleto toráxico.

Impresión diagnóstica:
Aterosclerosis aórtica. Aneurisma sacular del cayado aórtico con las características descritas. Enfisema pulmonar leve con fibrosis de predominio derecho. Ateromatosis aorto coronaria. Signos de valvulopatía aórtica. Linfonodo paratraqueal inferior derecho aumentado de tamaño.